TC de tórax
Descripción de hallazgos: Examen limitado por artefacto de movimiento que impide una adecuada evaluación de ramas subsegmentarias. Se obtiene adecuada opacificación de la arteria pulmonar y sus ramas, las que se encuentran permeables sin imágenes endoluminales sugerentes de trombos. Tronco de la arteria pulmonar de calibre normal (2,5 cms). Árbol tráqueo-bronquial principal permeable. Grandes vasos mediastínicos de trayecto y calibre normal. Pulmones bien insuflados, sin sombras de condensación ni nódulos. En el segmento basal posterior del lóbulo inferior derecho se observan algunas zonas de enfisema centrolobulillar. Con areas de reticulo intralobulillar bilateral, que pudieran corresponder a areas de hipoventilacion. Finas bandas atelectásicas basales bilaterales. No se observa derrame pleural. No se observa linfonodos mediastínicos aumentados de tamaño. Corazón de tamaño normal, no se observa derrame pericárdico.
Impresión: Examen negativo para tromboembolismo pulmonar.